Tomografía computada de tórax
Hallazgos: Árbol traqueo bronquial principal permeable. Múltiples focos de condensación y bandas pleuroparenquimatosas bilaterales, de distribución predominantemente periférica y también algunas peribroncovasculares hacia las bases pulmonares, donde además se observan algunas áreas de respeto subpleural.. Se asocian a engrosamiento de los septos y disminución de volumen pulmonar, con leve dilatación de algunos bronquios. Nódulo sólido de 10mmn el lóbulo inferior izquierdo (imagen 260), que parece corresponderse con un nódulo presente en estudio previo del 2016, actualmente de mayor tamaño. Trazas de enfisema centrolobulillar y paraseptal, estable. Pericardio sin alteraciones. No se aprecia derrame pleural. Corazón de tamaño normal. Grandes vasos mediastínicos de calibre y trayecto conservados. Pequeñas placas de ateroma calcificadas en el arco aórtico. Adenopatía subcarinal de 13 mm. El resto de los linfonodos mediastínicos menores de 10mm. Fracturas de los arcos costales posteriores desde la cuarta a octava costilla con signos de consolidación y elementos de cerclaje. Discontinuidad parcial del cerclaje en octava costilla. El arco anterior de la tercera costilla derecha es bifido.
Impresión: Hallazgos altamente sugerentes de neumonía, covid 19, con compromiso predominante de las imágenes de condensación asociadas a disminución de volumen y discreta alteración de la arquitectura bronquial. Nódulo pulmonar izquierdo indeteminado, que muestra aumento de tamaño. Se sugiere controlar una vez resuelto el cuadro actual. Enfisema pulmonar. Artrosis aórtica. Fracturas costales antiguas con signos de consolidación.